INFORME DE TC DE TÓRAX
DESCRIPCIÓN DE HALLAZGOS: Derrame pleural moderado bilateral mayor a derecha asociado a condensación atelectásica de ambos lóbulos inferiores y regiones posteriores de los superiores. Arbol traqueobronquial permeable. Tubo traqueal con su extremo distal a 3.4 cm de la carina. Opacidad en vidrio esmerilado inespecífica en la periferia de la língula, de aproximadamente 20 mm. Catéter yugular izquierdo con extremo distal en vena cava superior. Defecto de llene parcial en la vena cava superior derecha. Bandas atelectásicas bibasales. Grandes vasos de trayecto y calibre normal. Sonda enteral avanzada por el esófago hacia la región abdominal. No se observan linfonodos aumentados de tamaño a nivel del mediastino y el hilio que son de tamaño normal. No se observan a nivel del esqueleto torácico. Edema superficial de la pared torácica.
IMPRESIÓN: Derrame pleural moderado asociado a condensación bilateral. Imágenes en vidrio esmerilado a nivel de la língula inespecíficas. Trombosis parcial de vena yugular interna derecha.